TC de tórax

Hallazgos:
Grandes vasos mediastínicos de trayecto y calibre normales. Placas de ateroma calcificadas en aorta y arterias coronarias. Escaso enfisema distribuido fundamentalmente en lóbulos superiores. Elementos de fibrosis cortical de predominio basal, caracterizado por panal, reticulo y bronquiolectasias por tracción. Atelectasia cicatricial en el segmento apicoposterior del LSI, asociado a bronquiectasias por tracción. Imagen similar se observa en el lóbulo superior derecho. Nódulo subpleural en el segmento lateral del lóbulo medio, sin cambios ( 8 mm). Los restantes pequeños nódulos pulmonares menores de 4 mm no presentan variaciones significativas. No se observa derrame pleural ni neumotórax. Linfonodos mediastínicos sin cambios. Corazón de tamaño normal. Calcificaciones en territorio de arterias coronarias y en aorta. Acentuación de la cifosis dorsal.

Impresión:
Fibrosis pulmonar con patron UIP. Lesiones cicatriciales y bronquiectasias por tracción en lóbulos superiores. Enfisema pulmonar. Nódulo pulmonar derecho de 8 mm sin cambios.